Tomografía computada de tórax
Descripción de hallazgos: Árbol tráqueo-bronquial principal permeable. No se observan imágenes de condensación. Estabilidad de los nódulos pulmonares bilaterales conocidos de hasta 8 mm. Dos pequeños nódulos peribronquiales en lóbulo inferior derecho sin cambios (imagen 190). Las lesiones quísticas aéreas pulmonares pequeñas no presentan cambios. No han aparecido nuevos nódulos. Superficies pleurales y pericardio sin alteraciones. No se observa derrame pleural. Corazón de tamaño normal. Stent en ADA. Secuela de infarto septoapical del VI, con un trombo intracavitario apical en el VI, de similar tamaño y densidad. Grandes vasos mediastínicos de trayecto y calibre normales. No se observa linfonodos mediastínicos aumentados de tamaño. Esqueleto torácico sin lesiones de carácter agresivo. Reservorio de quimioterapia en la región pectoral derecha, con el extremo distal del catéter en la unión cavoatrial.
Impresión: Trombo intracavitario apical del VI de similares características. Estabilidad en el número y tamaño de los nódulos pulmonares bilaterales. Resto del examen sin cambios significativos que consignar.